Hallazgos:
Arbol tráqueo bronquial principal permeable. Nódulo sólido de 8 mm. en el segmento ápico posterior de lóbulo superior izquierdo (imagen 49), de considerable menor tamaño que en examen previo. También ha disminuido el nódulo observado en el segmento superior del lóbulo inferior izquierdo, actualmente de 6 mm (imagen 64). El nódulo del segmento lateral del lóbulo medio, también ha disminuido de tamaño, actualmente mide 2 mm (imagen 103). En ambos campos pulmonares, se observan múltiples pequeños nódulos no mayores de 4 mm. en menor cantidad que en examen previo. Signos de trombosis crónica, en relación a la vena yugular derecha, comprometiendo el tronco venoso braquiocefálico ipsilateral completamente ocluido, sin cambios. El trombo adherido a la pared de la vena yugular derecha se observa de menor tamaño. Catéter venoso yugular izquierdo con su extremo distal a nivel de la vena cava superior. Corazón de tamaño normal. Calcificación de las arterias coronarias. El tronco de la arteria pulmonar mide 27 mm., aorta ascendente mide 35 mm. y la aorta descendente mide 26 mm. Extensa ateromatosis a nivel aórtico, vasos supraaórticos y arterias coronarias, algunas de ellas calcificadas. No se identifican linfonodos mayores a 10 mm. No se observan lesiones óseas destructivas.

Impresión diagnóstica:
Regresión parcial de nódulos pulmonares en control. Ateromatosis aórtica, de vasos supraaórticos y coronarios. Trombosis crónica de vena yugular derecha y tronco venoso braquiocefálico ipsilateral.